Informe de TC de tórax
Hallazgos: Examen técnicamente adecuado, con buena opacificación de la arteria pulmonar y sus ramas. No se observan defectos de llene en el árbol arterial pulmonar compatibles con trombos. Tronco de la arteria pulmonar de 27 mm de diámetro. Cámaras cardiacas de tamaño conservado, con relación VD/VI < 1. Grandes vasos mediastínicos sin alteraciones. Adenopatías periaórticas que miden hasta 11 mm de diámetro mayor. Superficies pleurales sin alteraciones. Leve derrame pericárdico. Árbol traqueo-bronquial principal permeable. Pulmones adecuadamente insuflados, sin imágenes de condensación ni nódulos significativos. Esqueleto torácico sin lesiones.
Impresión diagnóstica: Examen sin evidencias tomográficas de tromboembolismo pulmonar. Pequeñas adenopatías periaórticas. Leve derrame pericárdico.